Informe de TC de tórax
Hallazgos: Árbol tráqueo-bronquial principal permeable. Tubo endotraqueal con extremo distal a 1 cm de la carina. Grandes vasos mediastínicos de trayecto y calibre normal. Tronco pulmonar de calibre normal. No se observan defectos de llene endoluminal sugerentes de trombo. Catéter venoso central izquierdo incursado sobre sí mismo, con extremo distal en la vena innominada izquierda, con aparente componente extraluminal. Se observa opacificación por medio de contraste de la vena ácigos y algunas venas intercostales. Múltiples opacidades nodulares bilaterales, la mayoría de ellas en vidrio esmerilado. No se aprecian focos de condensación. Engrosamiento focal del instersticio periférico del segmento apico-posterior del LSI. Imagen quística de hasta 16 mm en el LID. Lesiones quísticas en ambos lóbulos inferiores. Derrame pleural bilateral de leve cuantía con atelectasias bilaterales pasivas. No se observa linfonodos mediastínicos aumentados de tamaño. Corazón de tamaño normal.
Impresión: Múltiples opacidades nodulares bilaterales en vidrio esmerilado que dado el contexto clínico pueden corresponder a implantes secundarios, en el diagnóstico diferencial considerar un origen infeccioso. Engrosamiento del instersticio periférico en el LSI, inespecífico. Derrame pleural bilateral de leve cuantía con atelectasias asociadas. Tubo traqueal bien posicionado. Catéter venoso central izquierdo mal posicionado.